TC DE TÓRAX
DESCRIPCIÓN DE HALLAZGOS: Leve artefacto de movimiento respiratorio. Adecuado contraste de arterias pulmonares y ramas principales. No se observa defectos de llene sugerentes de trombos. Tronco de la arteria pulmonar de calibre normal, de 23 mm. Corazón de tamaño normal, con una relación de VD/VI menor a 1. Linfonodos mediastínicos e hiliares de hasta 8 mm, a nivel subcarinal y en hilio izquierdo. Aorta de calibre conservado. Vía aérea principal permeable. No se observa imágenes de condensación. No se observa derrame pleural ni neumotórax. Algunas imágenes quísticas de hasta 6 mm en los lóbulos superiores. Pequeña hernia hiatal por deslizamiento.
IMPRESIÓN DIAGNÓSTICA: Examen sin evidencias de tromboembolismo pulmonar. Linfonodos mediastínicos e hiliares levemente aumentados de tamaño. Pequeña hernia hiatal por deslizamiento.